TC de tórax
Hallazgos: Árbol tráqueo-bronquial principal permeable. Grandes vasos mediastínicos de trayecto y calibre normal. Calcificaciones parietales en aorta descendente. Pulmones sin imágenes de condensación ni nódulos mayores de 3 mm. Finas opacidades lineales periféricas en banda en lóbulos inferiores de aspecto atelectásico. No se observa derrame pleural. No se observan linfonodos mediastínicos aumentados de tamaño. Corazón de tamaño normal. En imágenes de abdomen superior se observa disminución difusa de la densidad del hígado.
Impresión: Ateromatosis aórtica. Esteatosis hepática.